Descripción de hallazgos:
Examen técnicamente adecuado, con buena opacificación de la arteria pulmonar y sus ramas. No se observan defectos de llene en el árbol arterial pulmonar compatibles con trombos. Tronco de la arteria pulmonar es de calibre normal, mide 20 mm de diámetro. Cámaras cardiacas de tamaño conservado, con relación VD/VI < 1. Grandes vasos de calibre y trayecto conservado. Calcificaciones parietales aórticas y en válvula aórtica. Pericardio sin alteraciones. No se observan adenopatías mediastínicas. Árbol traqueo-bronquial principal permeable, con algunas secreciones. Ya no se observa tubo de traqueostomía. Han disminuido significativamente focos de condensación bilaterales persistiendo àreas de vidrio esmerilado y bandas parenquimatosas, mayor en el lóbulos inferiores y segmento posterior derecho y apicoposterior de lóbulos superiores. Material de sutura pulmonar derecho. No se observa derrame pleural ni neumotórax. Sonda enteral avanzada hasta cuerpo gástrico.

Impresión diagnóstica:
Examen sin evidencia de tromboembolismo pulmonar. Neumonía multifocal con significativa disminución de compromiso pulmonar respecto a estudio previo. Resto sin cambios.